Informe de TC de tórax
Hallazgos: Árbol tráqueo bronquial principal permeable. Traqueocele posterolateral derecho. No se observa imágenes de condensación ni nódulos mayores de 4 mm. Existe hacia las bases retículo subpleural con tenue vidrio esmerilado, reflejando compromiso intersticial, con algunas pequeñas imágenes quísticas basales izquierdas subpleurales y escasas bronquiolectasias por tracción. No se observa panal. Superficies pleurales y pericardio sin alteraciones. Corazón de tamaño normal. Marcadas placas calcificadas coronarias. Grandes vasos mediastínicos de calibre y trayecto conservado. Ateromatosis aórtica y de vasos supraaórticos. No se observa linfonodos mediastínicos mayores de 10 mm de diámetro menor. No se observa lesiones óseas traumáticas ni destructivas evidentes.
Impresión diagnóstica: Signos enfermedad intersticial pulmonar inicial con algunos elementos de fibrosis. Ateromatosis coronaria, aórtica y de troncos supraaórticos.